INFORME DE TC DE TÓRAX
HALLAZGOS: Pulmones levemente hipoinsuflados. En estas condiciones se identifica: Traquea y bronquios principales permeables. Persisten opacidades reticulares de distribución periférica, con compromiso de lóbulos superiores e inferiores, con leve mayor compromiso de los senos costofrénicos que en examen previo, mas notorio a derecha. No se observa panalización. No observo nódulos pulmonares ni condensación. Aorta y arteria pulmonar de calibre y trayecto normales, se observa arteria subclavia aberrante derecha como variante anatómica. Corazón de tamaño normal. No se observa derrame pleural ni pericardico. Linfonodo paracardiaco anterior, de menor tamaño. Algunos linfonodos mediastínicas aumentados de tamaño, menores de 10 mm.
IMPRESIÓN DIAGNÓSTICA: Persiste enfermedad pulmonar difusa, con escasos elementos de fibrosis.